TC DE TÓRAX

HALLAZGOS:
Examen técnicamente adecuado, con buena representación de la aorta torácica. Raíz aórtica de morfología tricúspide con diámetros de : Anillo 25 mm., senos 30 mm., unión seno-tubular 32 mm., aorta ascendente tubular de 35 mm. Arco aórtico de calibre normal con ramificación convencional de los troncos supraaórticos los cuales son permeables sin placas significativas a este nivel. Aorta descendente torácica de calibre y trayecto normal. Placas de ateroma de un espesor no mayor a los 3 mm. y superficie regular, predominantemente no calcificadas, ubicadas en el arco y segmento descendente que no disminuye en el calibre del lumen. Arteria pulmonar de calibre normal, permeable. Corazón de tamaño conservado . No hay alteraciones en el pericardio. Tráquea y bronquios principales permeables, escasas secreciones adosadas a la luz de la tráquea. No se demostró áreas de condensación, nódulos o masas pulmonares.

IMPRESIÓN DIAGNÓSTICA:
Leve ateroma del arco aórtico no complicado que también compromete aorta descendente.